Hallazgos: Tubo traqueal a 20 mm de la carina, bien posicionado. Leve derrame pleural bilateral, algo mayor a derecha, sin loculaciones. Atelectasias pasivas de ambos lóbulos inferiores. Focos de condensación y vidrio esmerilado parcheados, de predominio peribroncovascular en lóbulos superiores e inferiores. Pericardio sin alteraciones. Corazón con dilatación del VI. Placas ateromatosas calcificadas coronarias. Catéter venoso central derecho con extremo distal en vena cava derecha. Grandes vasos mediastínicos de trayecto y calibre normales. Algunas placas calcificadas aorticas. No se observan linfonodos mediastínicos mayores de 10 mm de diámetro menor. Sonda enteral avanzada hasta el estómago. Esqueleto torácico sin lesiones traumáticas ni infiltrativas evidentes.
Impresión diagnóstica: Focos de condensación y vidrio esmerilado bilaterales compatibles con compromiso inflamatorio-infeccioso. Derrame pleural leve bilateral mayor a derecha. Atelectasias pasivas bilaterales. Cardiomegalia. Ateromatosis coronaria.